TC de tórax
Descripción de hallazgos: Árbol tráqueo-bronquial principal permeable. Grandes vasos mediastínicos de trayecto y calibre normal. Pulmones bien insuflados, sin imágenes de condensación ni nódulos. No se observa derrame pleural. No se observa linfonodos mediastínicos aumentados de tamaño. Algunos linfonodos subcarinales parcialmente calcificados. Corazón de tamaño normal.
Impresión diagnóstica: Examen sin hallazgos patológicos.